TOMOGRAFÍA COMPUTADA DE TÓRAX

DESCRIPCIÓN DE HALLAZGOS:
Tráquea y bronquios permeables y de calibre normal. Pequeños nódulos de 2 mm en el segmento anterior del lóbulo inferior derecho. Nódulo de 3 mm en el segmento superior del lóbulo inferior izquierdo. No se observan otros nódulos. No se observan focos de condensación. Grandes vasos de calibre y trayecto normal. Aumento de tamaño de las cavidades cardiacas derechas. Pericardio sin alteración. Linfonodos mediastínicos normales. Pequeño traqueocele derecho.

IMPRESIÓN:
Pequeños nódulos pulmonares de naturaleza indeterminada.